Informe de TC de tórax

Hallazgos:
Se logra adecuado contraste a nivel de arteria pulmonar y ramas segmentarias. Se observan defectos de llene sugerentes de trombos en las ramas del segmento anterior y apical del lóbulo superior derecho, en la arteria del lóbulo medio que se extiende hacia sus ramas mediales y laterales, y en el origen de la arteria del lóbulo inferior derecho que se extiende hacia sus ramas del segmento superior y basales. A izquierda se observan imágenes sugerentes de trombos en las ramas de los segmentos anterior del lóbulo superior, en las ramas de la língula superior e inferior, así como en el origen de las ramas segmentarias basales que se extiende hacia el segmento basal anteromedial. Arteria pulmonar a nivel de la bifurcación mide 25mm. Cámaras cardiacas de tamaño normal, sin desviación de septo y con relación VD/VI menor a 1, sin signos de sobrecarga ventricular derecha. Grandes vasos mediastínicos de trayecto y calibre normal. Focos de condensación triangulares, de base pleural, rodeados de un halo en vidrio esmerilado, ubicados en los segmentos basal anterior y basal lateral del lóbulo inferior derecho, en el segmento lateral del lóbulo medio, en la língula y en el segmento basal anteromedial del lóbulo inferior izquierdo. No se observa derrame pleural. Árbol tráqueo-bronquial principal permeable. No se observa linfonodos mediastínicos aumentados de tamaño. Implantes mamarios bilaterales sin signos de complicación evidente por este método de estudio.

Impresión:
Tromboembolismo pulmonar bilateral que compromete las ramas del lóbulo medio, lóbulo inferior derecho y ramas segmentarias bilaterales según lo descrito. No hay signos de sobrecarga ventricular. Focos de condensación múltiples bilaterales que por su morfología podrían corresponder a infartos pulmonares o hemorragia.